TC de tórax
Hallazgos: Aorta de calibre normal. Escasas placas calcificadas a nivel del arco. No se observa desplazamiento de la íntima. No se observa imagen sugerente de hematoma intramural ni úlcera penetrante. La arteria pulmonar se observa de calibre normal. No se identifica defecto de llene sugerente de trombo. Cámaras cardiacas de tamaño normal. No observo derrame pericárdico. Insuflación pulmonar adecuada. Arbol traqueobronquial principal permeable. No se observa foco de condensación.